TC de tórax

Descripción de hallazgos:
Se logra adecuado contraste a nivel de arteria pulmonar y ramas segmentarias. No se observan defectos de llene sugerentes de trombos. Arteria pulmonar a nivel de la bifurcación de calibre normal, mide 25 mm. Cámaras cardiacas de tamaño normal, sin desviación de septo y con relación VD/VI menor a 1. Árbol tráqueo-bronquial principal permeable. Grandes vasos mediastínicos de trayecto y calibre normal. Pequeñas placas de ateroma calcificadas en el botón aórtico. Pulmones poco insuflados, en este contexto se observan opacidades en vidrio esmerilado bilaterales. No se observan nódulos. No se observa derrame pleural. No se observa linfonodos mediastínicos aumentados de tamaño. Hernia hiatal con fondo y parte de cuerpo gástrico en situación intratorácica. En el segmento hepático VII-VIII se observa una lesión focal hepática hipodensa de hasta 23 mm que en la fase contrastada presenta un realce periférico. Vía biliar extrahepática dilatada mide hasta 15 mm a nivel de hepatocolédoco, sin factor obstructivo.

Impresión:
Examen negativo para tromboembolismo pulmonar. Hernia hiatal. Lesión focal hepática de naturaleza indeterminada. Vía biliar extrahepática dilatada, sin causa evidente.